INFORME DE TC DE TÓRAX

HALLAZGOS:
Tráquea y bronquios principales permeables, de calibre normal. Parénquima pulmonar de estructura normal sin focos de condensación. Nódulo calcificado de 7 mm en segmento superior del LII. Nódulo de 5 mm en segmento anterior del LSD. Engrosamiento septal leve en segmentos basales bilaterales. Bandas atelectásicas bibasales. Mínimo derrame pleural bilateral. Catéter venoso subclavio derecho, con extremo distal en vena cava superior. Grandes vasos de trayecto normal. La aorta ascendente mide 30 mm y la descendente 24 mm. El tronco de la arteria pulmonar mide 26 mm. Corazón de tamaño normal. Pericardio sin alteraciones. Linfonodos mediastínicos, hiliares y parietales normales. Lesiones nodulares hipodensas tiroideas izquierdas de 8 y 10 mm.

IMPRESIÓN:
Nódulo pulmonar derecho, de naturaleza indeterminada. Nódulo pulmonar izquierdo de aspecto benigno Mínimo derrame pleural bilateral. Pequeños nódulos tiroideos izquierdos.